Informe de TC de tórax
Hallazgos: Vía aérea principal permeable. Secreciones en los bronquios lobares izquierdos. Tubo traqueal en posición baja, a 11 mm de la carina. Derrame pleural bilateral moderado, con densidad de agua, sin lóculos, de leve menor cuantía que en examen previo. Atelectasia parcial de los lóbulos inferiores, también de menor cuantía. Han disminuido de tamaño y densidad las imagen nodulares periférica del lóbulo superior izquierdo y del segmento superior del lóbulo inferior derecho. También han disminuido algunas densidades en vidrio esmerilado perihiliares. No se observa condensaciones. Grandes vasos mediastínicos de calibre normal. Corazón de tamaño conservado. Leve derrame pericárdico. Catéteres centrales bilaterales con extremos en vena cava superior. Sonda enteral avanzada a abdomen. No se observa adenopatías. Persisten las fracturas de las plataformas superiores de cuerpos vertebrales dorsales bajos.
Impresión: Moderado derrame pleural bilateral, menor que en examen previo. Disminución de las opacidades nodulares y en vidrio esmerilado bilaterales. Resto sin cambios significativos.